Hallazgos: Árbol traqueo-bronquial principal permeable. Pulmones sin imágenes de condensación. Nódulo sólido con componente quístico aéreo de 7 mm ubicado en el segmento lateral del lóbulo medio (imagen 170), con tenue aumento de la atenuación en vidrio esmerilado del parénquima adyacente, sin cambios respecto a examen previo. Nódulos pulmonares sólidos de 3 mm en el segmento inferior de la língula (imagen 204) y en el segmento anterior del lóbulo superior derecho (140) sin cambios. Superficies pleurales y pericardio sin alteraciones. Corazón de tamaño normal. Grandes vasos mediastínicos de trayecto y calibre normales. No se observan linfonodos mediastínicos aumentados de tamaño. No se identifica la adenopatía cervical inferior derecha visualizada en estudio previo. Esqueleto torácico sin lesiones infiltrativas. Lesión focal hepática en el segmento IV con aspecto de hemangioma.
Impresión: Control de nódulos pulmonares bilaterales, con nódulo principal en el lóbulo medio, sin cambios significativos.